Informe de TC de tórax

Hallazgos:
Tráquea permeable con tubo de traqueal a 34 mm de la carina y secreciones. Condensación casi completa del lóbulo inferior derecho y el lóbulo medio, con algunos focos de relleno alveolar y opacidades nodulares en el lóbulo superior derecho izquierdo y língula. Atelectasia del lóbulo inferior izquierdo con broncograma mucoso y secreciones en el bronquio para el LII. Leve derrame pleural izquierdo, sin signos de tabicación. Tubo de drenaje multipropósito ingresando por flanco derecho con su extremo distal en la cavidad pleural derecha, asociado a mínimo derrame pleural ipsilateral. Pericardio fino. Corazón de tamaño normal. Grandes vasos mediastínicos de calibre y trayecto normal. Catéter venoso derecho y subclavio izquierdo, con sus extremos distales en la vena cava superior. No se observan linfonodos mediastínicos aumentados de tamaño. Esqueleto torácico sin lesiones óseas traumáticas ni infiltrativas evidentes. Sonda enteral con su extremo distal infradiafragmático. Aumento de partes blandas de la región clavicular y cervical izquierda, con mayor probabilidad secundario a la instalación del catéter venoso. No se observan colecciones.

Impresión:
Extensa condensación derecha que compromete el lóbulo medio e inferior derecho y algunas opacidades de relleno alveolar en lóbulos superiores y língula, con aspecto de neumonia. Atetectasia del lóbulo inferior izquierdo asociado al derrame y obstructiva por secreciones bronquiales. Leve derrame pleural bilateral, mayor a izquierda.